Informe de TC de tórax
Hallazgos: Tubo traqueal bien posicionado. Vía aérea central permeable, de calibre normal. Pulmones moderadamente insuflados con atelectasia pasiva de segmentos basales del lóbulo inferior izquierdo, no observo focos de condensación. No hay derrame pleural ni derrame pericárdico significativos en este examen. Aorta torácica permeable, persiste ateromatosis de predominio calcificada del arco y de troncos supraaórticos. Ateromatosis coronaria. Arteria pulmonar permeable en segmentos centrales, de calibre conservado. Corazón de tamaño normal. En esófago torácico se observa un drenaje tubular, que se exterioriza a través del abdomen, no observo colecciones periesofágicas ni mediastínicas; línea de sutura a nivel de la unión gastroesofágica. Suturas cervicales bajas a izquierda, no observo colecciones cervicales bajas. Vía venosa central yugular derecha con extremo distal en vena cava superior.
Impresión: Atelectasia pasiva en lóbulo inferior izquierdo. Se ha resuelto gran parte del derrame pleural. Resto sin variación significativa.